Tomografía computada de tórax
Hallazgos: Árbol tráqueo-bronquial principal permeable. Grandes vasos mediastínicos de trayecto y calibre normal. Pulmones bien insuflados, sin imágenes de condensación ni nódulos. Bandas atelectásicas bibasales No se observa derrame pleural. No se observa linfonodos mediastínicos aumentados de tamaño. Corazón de tamaño normal. Ateromatosis aortica. Catéter venoso central derecho con extremo distal en aurícula derecha. Hernia hiatal con ascenso del fondo gástrico.
Impresión: Bandas atelectasicas bibasales. Ateromatosis aortica. Hernia hiatal.